Tomografía computada de tórax

Descripción de hallazgos:
Vía aérea principal permeable, con tubo traqueal con extremo distal a 56 mm de la carina. No se observa condensaciones. Atelectasias bibasales. No se identifica nódulos pulmonares sospechosos. Derrame pleural izquierdo. Tubo pleural izquierdo con extremo distal en la región posterobasal del espacio pleural. Grandes vasos del mediastino permeables y de calibre conservado. Corazón de tamaño normal. Calcificaciones en arterias coronarias, pared aórtica y troncos supraaórticos. No se observa derrame pericárdico. Linfonodos mediastínicos de tamaño normal. Sonda enteral avanzada a estómago. Catéter central derecho con extremo distal en vena cava superior. Leve enfisema de partes blandas de la pared torácica izquierda.

Impresión:
Atelectasia bibasales y mínimo derrame pleural izquierdo. Ateromatosis aortocoronaria y de troncos supraaórticos.